Informe de TC de tórax

Hallazgos:
Vía aérea principal permeable. No se observa focos de condensación ni nódulos pulmonares sospechosos. No se observa derrame pleural. Grandes vasos mediastínicos de calibre normal. Corazón de tamaño normal, sin derrame pericárdico. No se identifica adenopatías mediastínicas, hiliares ni axilares. Esqueleto torácico sin lesiones de tipo infiltrativo. Disminución difusa de la densidad hepática.

Impresión:
Esteatosis hepática difusa.